TOMOGRAFÍA COMPUTADA DE TÓRAX

DESCRIPCIÓN DE HALLAZGOS:
Vía aérea principal permeable. No se observa focos de condensación ni nódulos pulmonares. Bandas parenquimatosas en segmento apical del lóbulo superior derecho y en la língula. Aumento de tamaño de la glándula tiroides. Tronco de la arteria pulmonar dilatado, mide 34 mm. Aorta permeable y de calibre normal, con placas de ateroma parietales. Imagen tubular hipodensa en el lumen de la vena cava superior, no caracterizable debido a artefacto por endurecimiento del haz secundario a medio de contraste. Corazón aumentado de tamaño por dilatación de la aurícula izquierda. Calcificación del anillo mitral. No se observa derrame pericárdico. Hernia hiatal por deslizamiento. No se observa derrame ni nódulos pleurales. Marcapasos en pared torácica anterior izquierda, con extremos de electrodos en orejuela derecha y tercio medio septal del VD. Enfisema y leve aumento de densidad partes blandas adyacentes a la unidad generadora. Sin lesiones óseas de carácter agresivo. Catéter central periférico derecho con extremo distal en vena braquiocefálica derecha. Sin lesiones óseas de carácter agresivo.

IMPRESIÓN DIAGNÓSTICA:
Sin evidencia de diseminación torácica. Ateromatosis aórtica. Dilatación de la arteria pulmonar. Bocio. Hernia hiatal.